Informe de TC de tórax

Hallazgos:
Árbol tráqueo-bronquial principal permeable. Grandes vasos mediastínicos de trayecto y calibre normal. Ateromatosis cálcica de aorta torácica. Pulmones bien insuflados, con numerosos focos de condensación que comprometen el lóbulo superior izquierdo y los segmentos basal posterior de los lóbulos inferior izquierdo y superior del lóbulo inferior derecho, asociado vidrio esmerilado en el lóbulo superior izquierdo y algunas areas con imágenes centrolobulillares en “arbol en brote”. Atelectasia subsegmentaria en el lóbulo superior derecho. No se observa derrame pleural a derecha. Mínimo derrame pleural a izquierda. No se observa linfonodos mediastínicos aumentados de tamaño. Corazón de tamaño normal. Espondilosis dorsal.

Impresión:
Múltiples focos de condensación, de predominio en el lóbulo superior izquierdo, compatible con diagnóstico de referencia.